Descripción de hallazgos: Cánula de traqueostomia con extremo distal a 25 mm de la carina. Secreciones bronquiales sobre el nivel de la cánula, en el tercio distal de la tráquea y bronquios fuentes, no oclusivas. Similar distribución de las condensaciones bilaterales, sólo hay leve disminución de tamaño de las condensaciones de los segmentos basales, mayor a derecha, determinan mayor dilatación bronquial y distorsión de la arquitectura que en estudio previo. Tubo de drenaje pleural izquierdo en el aspecto lateral de la cisura mayor, sin cambios de posición. Persiste mínimo neumotórax izquierdo y neumomediastino anterior bajo. Menor cuantía derrame pleural y pericárdico, actualmente laminares. Corazón y grandes vasos mediastínicos sin cambios significativos. Tronco de la arteria pulmonar mide 37 mm en su diámetro transverso. Vías venosas centrales y sonda enteral sin cambios de posición. No se observaron adenopatías. Menor volumen y densidad de la imagen sugerente de hematoma del plano muscular de la pared torácica derecha inferior. Resto del estudio sin cambios.
Impresión: Neumonía multifocal bilateral, con mínima menor extensión de los focos de condensación y signos de organización. Derrame pleural y pericárdico laminar. Imagen sugerente de hematoma de la pared torácica derecha, de menor volumen. Neumotórax y neumomediastino izquierdos laminares. Dilatación del tronco de la arteria pulmonar, sugerente de hipertensión pulmonar. Resto del estudio sin cambios.